INFORME DE TC DE TÓRAX

ANTECEDENTES:
Carcinoide bronquial operado. Control.

HALLAZGOS:
Tráquea y bronquios permeables. Lobectomía inferior y media. No se observan focos de condensación ni nódulos sospechosos. Pequeño nódulo pulmonar derecho sin variaciones (imagen 248). Derrame pleural derecho leve residual basal derecho, sin variaciones. Aorta torácica y arteria pulmonar de calibre conservado. Corazón de tamaño normal. No se observan adenopatías hiliares o mediastínicas. Clips quirúrgicos en el mediastino. Linfonodos cervicales inferiores y axilares normales. Estructura ósea sin lesiones destructivas o infiltrativas.

IMPRESIÓN:
Cambios quirúrgicos en el hemitórax derecho. Pequeño nódulo pulmonar derecho estable. Derrame pleural derecho leve residual. No se observan signos de recidiva de su enfermedad.